Hallazgos: Persiste flap de disección y aneurisma de la aorta ascendente, que se extiende desde la raíz de la aorta hasta el cayado, previo a la emergencia del tronco arterial braquiocefálico, con un diámetro mayor de 66 mm., similar al examen previo. Mantiene amplio desgarro de la intima y comunicación interlumen, con un flap grueso discontinuo. No compromete plano valvular ni origenes coronarios. Troncos arteriales supraaórticos y arterias coronarias permeables. Placas de ateroma calcificadas en aorta y ramas supraaorticas. Corazón aumentado de tamaño, con crecimiento biauricular. Calcificaciones en arterias descendente anterior y en el plano valvular mitral y aórtico. El tronco de la arteria pulmonar mide 33 mm. No se observa linfonodos mediastínicos mayores de 10 mm. Vía aérea principal permeable. No se observa imagen de condensación. Leve derrame pleural derecho. No se observa neumotórax. Hígado disminuido de tamaño y de contornos nodulares. Leve cantidad de líquido libre peritoneal. Persisten lesiones de aspecto q uístico en cabeza y cola pancreática y renales bilaterales, de similares características y tamaño. Nódulo mamario derecho de 17 mm.
Impresión diagnóstica: Control de disección y aneurisma de aorta ascendente, de similar tamaño y características con respecto al examen previo. Ateroesclerosis aórtica, ramas supraaórticas y arteria descendente anterior. Leve derrame pleural derecho. Signos de daño hepático crónico, con leve ascitis. Nódulo mamario derecho. Se sugiere caracterización con mamografía.